TC de tórax

Hallazgos:
Se identifican múltiples nódulos sólidos pulmonares bilaterales de distribución aleatoria, de morfología variable y sin cavitaciones, de distintos tamaños, el mayor de 10 mm de diámetro mayor en el segmento anterior del LSI. No se observa imágenes de condensación. Superficies pleurales y pericardio sin alteraciones. Corazón de tamaño normal. Grandes vasos mediastínicos de trayecto y calibre normales. No se observa linfonodos mediastínicos aumentados de tamaño. Esqueleto torácico sin lesiones infiltrativas. En el plano subcutáneo profundo de la pared torácica anterior, en la línea media a la altura del manubrio esternal se observa un nódulo bien delimitado de 7 mm (imagen 78, serie 2), que contacta el plano muscular, cuya naturaleza no es posible precisar.

Impresión:
Nódulos pulmonares bilaterales compatibles con implantes secundarios. Pequeño nódulo subcutáneo de la pared torácica, de naturaleza indeterminada.